TC de tórax

Hallazgos:
Vía aérea principal permeable, levemente dilatada, especialmente a nivel central y con engrosamiento de la pared. Escaso enfisema paraseptal bilateral. Nódulo pulmonar de 5 mm en segmento lateral del lóbulo medio (imagen 112). No se observa imágenes de condensación. Superficies pleurales sin alteraciones. Corazón de tamaño normal. Pericardio sin alteraciones. Grandes vasos mediastínicos de calibre y trayecto normal. Pequeñas placas de ateroma calcificadas en origen de arteria subclavia izquierda y arteria coronaria izquierda. No se observa linfonodos mediastínicos aumentados de tamaño. Pequeñas hernias diafragmáticas posteriores bilaterales, con contenido adiposo. Esqueleto torácico sin evidencias de lesiones infiltrativas. Imágenes hipodensas hepáticas y en riñón derecho, de aspecto quístico.

Impresión:
Enfisema pulmonar leve. Dilatación bronquial. Nódulo pulmonar en lóbulo medio, inespecífico.